TC DE TÓRAX

HALLAZGOS:
Árbol traqueo-bronquial principal permeable. Pequeño nódulo de 3 mm en el segmento basal lateral del lóbulo inferior derecho (imagen 185). Nódulo menor de 2 mm en el segmento anterior del lóbulo superior izquierdo (imagen 75). Dos nódulos adyacentes a la cisura mayor izquierda, uno de 2 mm (imagen 150) y otro de 7 mm (imagen 161), ovalado, que impresiona un linfonodo. Un nódulo de 3 mm (imagen 189) en el segmento superior de la língula. No se observan focos de condensación ni nódulos de carácter sospechoso. Mínimo enfisema en el lóbulo superior derecho. Superficies pleurales y pericardio sin alteraciones. Corazón de tamaño normal. Grandes vasos mediastínicos de calibre y trayecto normales. Placas de ateroma calcificadas en el arco aórtico y calcificaciones en la válvula aórtica. Pequeños linfonodos mediastínicos en el grupo paratraqueal inferior derecho, para aórtico y subaórticos de hasta 6 mm. No se identifican linfonodos mediastínicos mayores de 10 mm. Esqueleto torácico sin lesiones traumáticas ni infiltrativas evidentes. Quistes renales.

IMPRESIÓN:
Mínimo enfisema pulmonar. Ateromatosis aórtica.